Descripción de hallazgos: Tráquea y bronquios permeables y de calibre normal. Moderado enfisema centrolobulillar y paraseptal. Opacidades reticulares periféricas bilaterales con imágenes de panalización en ambos pulmones, de predominio basal. Bronquiectasias por tracción en relación a los focos de fibrosis descritos. No se observan nódulos pulmonares ni focos de consolidación. Superficies pleurales normales. La aorta ascendente mide 3.6 y la descendente 3 cm. La arteria pulmonar principal mide 2.5 cm. Placas cálcicas de arteriosclerosis en aorta y arterias coronarias. Corazón de tamaño normal. Linfonodos mediastínicos de tamaño normal.
Impresión: · Moderado enfisema pulmonar centrolobulillar y paraseptal. · Hallazgos de enfermedad pulmonar intersticial con características de neumonía intersticial usual. · Ateromatosis aórtica y de arterias coronarias.